Tomografía computada de tórax
Hallazgos: Aorta torácica permeable y de calibre normal, con calcificaciones parietales. No se observa flap de disección, hematoma intramural ni cambios inflamatorios perivasculares. Tampoco signos de sangrado activo en el tórax. Troncos supraaórticos permeables. El tronco arterial pulmonar mide 30 mm, está permeable, así como las ramas principales. Corazón de tamaño normal, calcificaciones en los velos de la válvula aórtica y arterias coronarias. Leve derrame pericárdico. Derrame pleural laminar bilateral, no se observa neumotórax. Gran hernia diafragmática por defecto de aproximadamente 6,7 cm, con estómago completamente ascendido al tórax, este se encuentra parcialmente distendido, presenta rotación incompleta en el eje principal del órgano. El esófago los segmentos medio y distal está parcialmente comprimido por el estómago, presenta engrosamiento de aspecto edematoso de la pared medio - distal. Clips metálicos aparentemente en el cuerpo gástrico. No se observa colecciones mediastínicas ni neumomediastino. Aumento difuso de tamaño de la glándula tiroides. No se observa adenopatías. Vía aérea principal permeable. Atelectasias en banda bibasales. No se observa condensaciones ni nódulos de carácter sospechoso. Sin lesiones óseas de carácter agresivo.
Impresión diagnóstica: Gran hernia diafragmática, según lo descrito, con malrotación gástrica órgano-axial. Leve derrame pericárdico. Derrame pleural laminar bilateral. Bocio difuso. Ateromatosis aortocoronaria.